Antecedentes clínicos:
Cáncer gástrico IV. Respuesta completa a tratamiento, seguimiento. Se compara con último examen de junio de 2017.

Hallazgos:
Vía aérea principal permeable. No se observa focos de condensación. Tenue opacidad en vidrio esmerilado en el segmento medial del lóbulo medio. No se identifica nódulos pulmonares mayores de 5 mm. No se observa derrame pleural. Grandes vasos mediastínicos permeables y de calibre normal. Placas de ateroma parcialmente calcificadas aórticas y en el origen de los troncos supraaórticos. Corazón de tamaño normal. No se observa derrame pericárdico. Calcificaciones en arterias coronarias. Linfonodos mediastínicos de tamaño normal. Signos de esófago - entero anastomosis. Reservorio de quimioterapia en pared torácica anterior derecha con extremo distal de catéter en vena cava superior. Esqueleto torácico sin lesiones destructivas.

Impresión:
Sin evidencias de diseminación secundaria. Tenue foco de vidrio esmerilado en el lóbulo medio, inespecífico, pudiera ser de origen inflamatorio. Ateromatosis aortocoronaria.